INFORME DE TC DE TÓRAX

HALLAZGOS:
El hemidiafragma izquierdo se observa continuo, sin signos de herniación. Leve derrame pleural bilateral, loculado en el lado izquierdo con pequeños lóculos ubicado en la región medial-posterior y otro en la región posterior y también en la cisura mayor. Leve condensación subpleural basal bilateral. En ambos pulmones se observan focos de aumento de densidad en vidrio esmerilado y condensación de ubicación preferentemente peribronquial en el lado derecho y algo más difuso al lado izquierdo, que pueden corresponder a un compromiso infeccioso. Grandes vasos de configuración y calibre normal. Tubo traqueal bien situado. Ateromatosis aórtica. Corazón de tamaño normal. No se observan linfonodos mediastínicos aumentados de tamaño. Enfisema subcutáneo izquierdo.

IMPRESIÓN:
Hernia diafragmática operada. Leve derrame pleural bilateral, con pequeños lóculos en el lado izquierdo. Los focos de relleno alveolar y en vidrio esmerilado en el parénquima pulmonar pueden corresponder a un compromiso infeccioso. Enfisema subcutáneo izquierdo.